Tomografía computada de tórax

Descripción de hallazgos:
Tráquea y bronquios principales permeables, de calibre conservado. Parénquima pulmonar de estructura normal, sin focos de condensación. Pequeños nódulos pulmonares solidos bilaterales, sin cambios con respecto a control previo. Pleura de superficie lisa, sin derrame. Grandes vasos de trayecto conservado. La aorta ascendente mide 32 mm y la aorta descendente mide 24 mm. El tronco de la arteria pulmonar mide 25 mm. Corazón de tamaño normal.vPericardio sin alteraciones. Linfonodos mediastínicos e hiliares sin alteraciones.

Impresión:
Pequeños nódulos pulmonares de naturaleza indeterminada, estables en tamaño.